Tomografía computada de tórax

Hallazgos:
Tráquea y bronquios principales permeables. En el segmento apical del lóbulo superior derecho se observa un pequeño nódulo de 4 mm. No se observan otros nódulos. Superficies pleurales normales. Grandes vasos de configuración y calibre conservado. Corazón de tamaño normal. No se observan linfonodos hiliares o mediastínicos aumentados de tamaño. Estructura ósea conservada. Nódulo mamario izquierdo de 2.3 cm. de diámetro.

Impresión:
Pequeño nódulo pulmonar derecho de aspecto tomográfico indeterminado. Nódulo mamario izquierdo.